Tomografía computada de tórax
Hallazgos: Vía aérea principal permeable. No se observa focos de condensación. Enfisema centroacinar bilateral leve. Algunos pequeños nódulos pulmonares bilaterales menores de 4 mm, la mayoría calcificados y sin cambios respecto a estudio previo. No se observa derrame pleural. Grandes vasos mediastínicos permeables y de calibre conservado. Corazón de tamaño normal. Linfonodo mediastínico paratraqueal inferior izquierdo de 12 mm, también sin cambios significativos. Catéter central izquierdo con extremo distal en vena cava superior. Esqueleto torácico sin lesiones destructivas.
Impresión: Adenopatía mediastínica izquierda sin cambios. Enfisema pulmonar.